Informe de TC de tórax

Hallazgos:
Árbol traqueo-bronquial principal permeable, con algunas secreciones mucosas aisladas. Disminución del volumen pulmonar a derecha, con ascenso del hemidiafragma ipsilateral y atelectasias subsegmentarias del lóbulo medio y LID. Opacidad nodular subsólida de 8 mm, en el lóbulo superior derecho (imagen 131). Superficies pleurales lisas. No se identifica derrame pleural. Corazón de tamaño normal. No se observa derrame pericárdico. Grandes vasos mediastínicos permeables. Ateromatosis aórtica y de vasos supraaórticos. No se observan linfonodos mediastínicos aumentados de tamaño. Esqueleto torácico sin lesiones traumáticas ni destructivas. Leve espondilosis dorsolumbar. Calcificación retroareolar izquierda de 3 mm. Hernia hiatal, sin signos de complicación actual. Cambios post quirúrgicos en la unión gastroesofágica.

Impresión:
Ascenso del hemidiafragma derecho. Atelectasia pasiva adyacente. Pequeña opacidad nodular subsólida en el lóbulo superior derecho, inespecífica. Se sugiere controlar. Hernia hiatal, sin signos de complicación actual.